Tomografía computada de tórax

Hallazgos:
Buena opacificación de la arteria pulmonar y sus ramas. Pequeño defecto de llene subsegmentario basal posterior derecho. Tronco de la arteria pulmonar de 23 mm. Cámaras cardíacas de tamaño conservado, con relación del VD - VI menor de 1. Leve derrame pericárdico. Grandes vasos mediastínicos de trayecto y calibre normales. Ateromatosis cálcica aórtica. No se observa linfonodos mediastínicos aumentados de tamaño. Árbol traqueo-bronquial principal permeable. Bronquiectasias cilíndricas asociadas a atelectasia parcial en el lóbulo superior izquierdo . Focos de relleno alveolar y vidrio esmerilado que comprometen principalmente los lóbulos inferiores, relativamente simétrico. Quiste del espacio aéreo aislado en el LII. Bilateralmente se observan opacidades lineales irregulares asociado a leve dilatación bronquial que pueden estar en contexto de una enfermedad intersticial de base. Leve derrame pleural bilateral, mayor a izquierda, sin signos de tabicación. Esqueleto torácico sin lesiones traumáticas ni destructivas.

Impresión:
Compatible con pequeño TEP subsegmentario basal derecho. Focos de relleno alveolar bilaterales que pueden corresponder a neumonia. Opacidades lineales irregulares bilaterales que sugiere una enfermedad intersticial y que sería mejor valorar una vez resuelto el cuadro agudo. Bronquiectasias en el LSI. Leve derrame pleural bilateral, mayor a izquierda. Leve derrame pericárdico. Ateromatosis aórtica.